HALLAZGOS:
Árbol tráqueo-bronquial principal permeable. Engrosamiento de las paredes bronquiales bilateral, mayor en lóbulos inferiores, con escasos fenómenos de impactación mucosa en vía aérea distal. Pequeña imagen aérea adyacente al bronquio fuente derecho. Grandes vasos mediastínicos de trayecto y calibre normales. Placa de ateroma calcificada en aorta ascendente. Pulmones sin imágenes de condensación ni nódulos mayores de 3 mm. No se observa derrame pleural. No se observan linfonodos mediastínicos mayores de 10 mm. Corazón de tamaño normal. Calcificaciones en arterias coronarias.

IMPRESIÓN DIAGNÓSTICA:
Algunos signos de enfermedad de la vía aérea. Ateromatosis aortocoronaria.